Informe de TC de tórax

Hallazgos:
Tráquea y bronquios principales permeables. No hay nódulos pulmonares sospechoso. Nódulo pulmonar calcificado basal posterior derecho de 5 mm. Adenopatía retro esternal de 7 mm de diámetro corto a nivel de tronco supra aórticos. No observo otras adenopatías mediastínicas ni hiliares. Aorta torácica de calibre normal. Extensas calcificaciones en las arterias coronarias. Corazón de tamaño normal. No hay alteraciones peri cardicas. Abundantes várices esofágicos en tercio distal del esófago.

Impresión:
Ateromatosis coronaria. Várices esofágica.